INFORME DE TC DE TÓRAX
HALLAZGOS: Árbol traqueo-bronquial principal permeable. Pulmones sin imágenes de condensación. Pequeño nódulo subpleural de 3 mm en el segmento posterior del lóbulo superior derecho (imagen 115). Superficies pleurales y pericardio sin alteraciones. Corazón de tamaño normal. Grandes vasos mediastínicos de trayecto y calibre normales. No se observan linfonodos mediastínicos aumentados de tamaño. Esqueleto torácico sin lesiones traumáticas ni infiltrativas evidentes. Nódulo tiroideo hipodenso derecho de 5 mm.
IMPRESIÓN: Pequeño nódulo pulmonar del lóbulo superior derecho, de naturaleza indeterminada.